HALLAZGOS:
Adecuada opacificación de la arteria pulmonar y de sus ramas, no identificando defectos de llene compatibles con trombos en el árbol arterial pulmonar. Corazón de tamaño normal, con adecuada relación de las cámaras ventriculares. Calcificaciones en vasos coronarios. Tronco de la arteria pulmonar de 26mm, de calibre normal. Tráquea y bronquios principales permeables. Aumento de la densidad de las opacidades pulmonares bilaterales conservando similar distribución y extensión respecto a estudio previo. En este control predomina el compromiso condensante y las imágenes de relleno alveolar donde antes se observaba vidrio esmerilado, siendo mayores hacia el aspecto posterior de ambos campos pulmonares con cierto predominio en lóbulos superiores. No se aprecia derrame pleural ni pericárdico. No se observa linfonodos mediastínicos mayores de 10 mm. Resto sin cambios.

IMPRESIÓN:
Estudio sin evidencia de tromboembolismo pulmonar. Progresión en densidad de las imágenes de ocupación del espacio aéreo pulmonar conservando similar distribución y extensión, predominando en este control las áreas de condensación y relleno alveolar.